Tomografía computada de tórax
Antecedentes: Linfoma no Hodgkin. Neoplasia testicular.
Hallazgos: No se observan focos de condensación ni nódulos mayores de 3 mm. Superficies pleurales normales. Corazón y grandes vasos mediastínicos de tamaño normal. Linfonodos hiliares y mediastínicos sin alteraciones. Estructura ósea sin lesiones destructivas o infiltrativas.
Impresión: Examen sin hallazgos de diseminación o recidiva en el tórax.